Descripción de hallazgos:
Examen adquirido en espiración y artefactos de movimiento. Árbol tráqueo-bronquial principal permeable. Aorta de trayecto y calibre normal. El tronco de la arteria pulmonar mide 32 mm. Corazón aumentado de tamaño globalmente. Relación VD/VI menor a 1. Pulmones hipoinsuflados, sin sombras de condensación ni nódulos. Opacidades subpleurales bibasales que pueden corresponder a fenómenos de hipoventilación. Bandas atelectásicas bibasales. Linfonodo mediastínico prevascular de 8 mm en eje corto. Sonda enteral con extremo distal en abdomen. Derrame pericardico laminar.

Impresión diagnóstica:
Derrames pleural y pericardico laminar. Cardiomegalia.